Informe de TC de tórax

Descripción de hallazgos:
Examen con artefacto de movimiento respiratorio y adquisición en espiración, buena opacificación de la arteria pulmonar y sus ramas. No se observa defectos de llene en el árbol arterial pulmonar compatibles con trombos. Tronco de la arteria pulmonar de 30 mm de diámetro. Corazón globalmente aumentado de tamaño, con relación VD/VI < 1. Calcificaciones coronarias. Algunas placas ateromatosas calcificadas en aorta y vasos supraaórticos. Árbol traqueo-bronquial principal permeable. No se observa focos de condensación ni nódulos sospechosos, tampoco derrame pleural. No se identifica adenopatías mediastínicas. Várices periesofágicas y signos de daño hepático crónico en las porciones visibles del abdomen. Esqueleto torácico sin evidencia de lesiones destructivas. Calcificación de 15 mm subfrénica derecha.

Impresión:
Examen sin evidencias de tromboembolismo pulmonar. Cardiomegalia. Ateromatosis aortocoronaria y de vasos supraaórticos.